TC de tórax

Descripción de hallazgos:
Árbol traqueo bronquial principal permeable, con engrosamiento bilateral de sus paredes y fenómenos de impactación mucosa de la vía periférica. Opacidades nodulares centrolobulillares pulmonares derechas, algunas con distribución en “árbol en brote”, con predominio en el lóbulo superior. Pequeño foco de relleno alveolar periférico en el segmento anterior del lóbulo superior derecho. Atelectasia subsegmentaria basal izquierda y en lóbulo medio. Superficies pleurales y pericardio sin alteraciones. Grandes vasos mediastínicos de calibre y trayecto conservado. Arteria pulmonar mide hasta 25 mm. Corazón de tamaño conservado. Linfonodos mediastínicos de hasta 11 mm paratraqueales inferiores e hiliares bilaterales, subcarinales, paraaórticos y prevasculares, algunos de ellos calcificados parcialmente. Esqueleto torácico sin lesiones destructivas.

Impresión:
Signos de bronquiolitis infecciosa según lo descrito, asociada a pequeño foco de relleno alveolar el LSD y adenopatías mediastínicas e hiliares. Considerar como etiología más probable TBC.